TOMOGRAFÍA COMPUTADA DE TÓRAX

HALLAZGOS:
Tráquea permeable. Engrosamiento difuso de las paredes bronquiales. Moderado enfisema paraseptal y centrolobulillar bilateral, de predominio en los lóbulos superiores. Masa pulmonar central sólida en el lóbulo superior derecho, de límites mal definidos, que determina amputación de las estructuras broncovasculares para dicho lóbulo, se extiende a del mediastino, cruzando la línea media en continuidad con conglomerados de adenopatías de centro hipodenso, paratraqueales superiores e inferiores derechas y del hilio. También se observa adenopatías de similares características en la región prevascular izquierda, cervical inferior derecha y subcarinales. Engrosamiento septal liso y del intersticio axial en el lóbulo superior derecho. Moderado derrame pleural derecho con densidad de agua, asociado a leve engrosamiento y realce de la superficie pleural posterior. Atelectasia parcial del LID. No se identifica neumotórax. Corazón de tamaño normal, desplazado hacia la izquierda por la masa antes descrita. Esta masa también comprime la vena cava superior, que presenta flujo filiforme. Severo derrame pericárdico, con un bolsillo anterior de 25 mm. Placas de ateromas mixtas en el arco aórtico y en el origen de los vasos supraaórticos. Linfonodos hiliares izquierdos de hasta 10 mm. Esqueleto torácico sin lesiones infiltrativas evidentes. Cambios degenerativos en la columna dorsal. Hernia hiatal por deslizamiento, con fondo gástrico ascendido el tórax. Nódulo sólido suprarrenal izquierdo de 20 mm y nódulo sólido de 10 mm intraabdominal adyacente a superficie diafragmática izquierda.

IMPRESIÓN:
Masa pulmonar central en el lóbulo superior derecho según lo descrito, asociada a adenopatías mediastínicas e hiliares, de aspecto neoplásico. Compromiso intersticial del lóbulo superior derecho, que puede corresponder a linfangitis carcinomatosa o a edema. Moderado derrame pleural derecho y severo derrame pericárdico Moderado enfisema pulmonar. Ateromatosis aórtica. Nódulo suprarrenal izquierdo y nódulo subdiafragmático izquierdo, que pueden corresponder a implantes secundarios. Hernia hiatal.